HALLAZGOS:
Tráquea y bronquios principales permeables. No se observan focos de condensación ni nódulos de carácter sospechoso. Opacidades pulmonares en banda y en vidrio esmerilado que determinan disminución de volumen periféricas en todos los lóbulos, mayores en las bases, se asocian a dilatación bronquial cilíndrica. No se observa derrame pleural. Grandes vasos mediastínicos de trayecto y calibre habitual. Corazón de tamaño normal, sin derrame pericárdico. No se observan linfonodos mayores a 10 mm. Estructura ósea sin lesiones de aspecto agresivo. En las porciones visibles del abdomen se identifica un tubo de gastrostomía cursando por la pared abdominal anterior hacia el antro gástrico.

IMPRESIÓN:
Opacidades pulmonares bilaterales, posiblemente de la evolución de una neumonía viral, según el antecedente clínico.